TC DE TÓRAX
DESCRIPCIÓN DE HALLAZGOS: No se observan defectos de llene en el territorio vascular pulmonar que sugieran trombos. Menor densidad de contraste en el pulmón derecho que impresiona secundario a bajo flujo. Dilatación de la arteria pulmonar de hasta 34 mm de diámetro transverso, asociado a aumento significativo de tamaño de las cavidades derechas. Desviación del septo a izquierda. Reflujo del medio de contraste hacia las venas hepáticas. El resto de los grandes vasos mediastínicos presentan calibre normal. Árbol tráqueo-bronquial principal permeable. Traqueomegalia con divertículos traqueales sin cambios. Disminución de volumen del pulmón derecho asociado a numerosas bronquiectasias quísticas agrupadas, algunas de las cuales presentan exudado líquido. El pulmón izquierdo muestra un patrón de atenuación en mosaico con bronquiectasias cilíndricas y varicosas en las áreas hiperinsufladas y algunas impactaciones mucosas. Presencia de múltiples nódulos centrolobulillares en los segmentos anterior, apicoposterior y lingulares, algunos con morfología de árbol en brote. Hallazgos de similar magnitud respecto a examen previo. Superficies pleurales lisas. No se observa derrame pleural. Linfonodos mediastínicos de tamaño normal. Esqueleto torácico sin lesiones traumáticas o destructivas.
IMPRESIÓN DIAGNÓSTICA: Examen sin hallazgos sugerentes tromboembolismo pulmonar. Traqueomegalia. Numerosas bronquiectasias bilaterales quísticas y varicosas, mayores a derecha. Atelectasia parcial del pulmón derecho. Hallazgos compatibles con bronquiolitis constrictiva. Signos de bronquiolitis infecciosa de predominio en el lóbulo superior izquierdo. Signos de hipertensión pulmonar severa.